INFORME DE TC DE TÓRAX

HALLAZGOS:
Árbol traqueo-bronquial principal permeable. Pulmones adecuadamente insuflados, sin imágenes de condensación Nódulo sólidos bilaterales menores de 6 mm, de aspecto benigno, sin cambios significativos respecto a estudio anterior. Tampoco han aparecido nuevos nódulos. Superficies pleurales y pericardio sin alteraciones. Corazón de tamaño normal. Grandes vasos mediastínicos de trayecto y calibre normales. El tronco de la arteria pulmonar mide 20mm. No se observan linfonodos mediastínicos aumentados de tamaño. Esqueleto torácico sin lesiones. Incidentalmente se observan al menos 3 lesiones focales hepáticas de aspecto quístico de hasta 36mm.

IMPRESIÓN DIAGNÓSTICA:
Control de nódulos pulmonares sin cambios respecto a estudio anterior.